HALLAZGOS: Se logra adecuado contraste a nivel de arteria pulmonar y ramas segmentarias. Se observa defecto de llene en segmento lateral del lóbulo inferior derecho, segmento anteromedial y lateral del lóbulo inferior izquierdo. Arteria pulmonar a nivel de la bifurcación de calibre normal (27mm). Cámaras cardiacas de tamaño normal, sin desviación de septo y con relación VD/VI menor a 1. Árbol tráqueo-bronquial principal permeable. Grandes vasos mediastínicos de trayecto y calibre normal Han disminuido las condensaciones segmentarias basales observadas en estudio previo. Permanecen sin cambios las areas en vidrio esmerilado de ambos lóbulos superiores. Neumotórax derecho asociado a pequeño derrame pleural ipsilateral de similar cuantia respecto a examen anterior. Presenta actualmente un tubo pleural con extremo distal paravertebral derecho. Ha aumentado el enfisema subcutaneo en superficie anterolateral de pared torácica. No se observa linfonodos mediastínicos aumentados de tamaño. En ventana osea se observan multiples fracturas de segunda a onceava costilla a nivel de arcos anteriores y posteriores.
IMPRESIÓN: Examen consistente con Tromboembolismo pulmonar segmentario, sin signos de sobrecarga cardiaca derecha. Neumotórax derecho de similar cuantía que en examen anterior. Leve derrame pleural derecho. Múltiples fracturas costales.